Hallazgos: Árbol traqueo-bronquial principal permeable, engrosamiento leve de las paredes bronquiales. Se observan cambios fibrosos parcheados bilaterales, asociados a dilatación bronquial cilíndrica y arrosariada, bandas parenquimatosas y escaso aumento atenuación en vidrio esmerilado. En el lóbulo superior derecho se observan algunas opacidades nodulares mal delimitadas y vidrio esmerilado de distribución septal. En el lóbulo medio se observa una pequeña condensación con atelectasia en el segmento lateral. No se observan nódulos sospechosos No se observa derrame pleural. Aorta torácica de trayecto y calibre conservado. Tronco de arteria pulmonar de calibre en el límite de la normalidad. Corazón de tamaño normal. No se observan linfonodos mediastínicos o hiliares aumentados de tamaño. Pericardio sin alteraciones. Corazón de tamaño normal. El tronco de la arteria pulmonar mide 31 mm. Grandes vasos mediastínicos de trayecto y calibre normales. No se observan linfonodos mediastínicos aumentados de tamaño. Esqueleto torácico sin lesiones traumáticas ni infiltrativas evidentes. Espondilosis dorsal.
Impresión: Cambios fibrosos y bronquiectasias parcheadas bilaterales. Las alteraciones asociadas en lóbulo superior y lóbulo medio podrían corresponder a manifestación de un compromiso infeccioso en regresión.